TC de tórax

Descripción de hallazgos:
Árbol traqueo-bronquial principal permeable, levemente engrosamiento difuso de las paredes bronquiales y algunas bronquiectasias cilíndricas, sin cambios. Pulmones sin imágenes de condensación. Nódulos pulmonares bilaterales de similares características y estables en tamaño, ubicados en LSD (imagen 81, 90 y 163), LM (imagen 222) y LII (imagen 211). No han aparecido otros nódulos. Moderado enfisema pulmonar centrolobulillar y leve enfisema paraseptal bilateral. Lesión quística redondeada de 6 mm, con leve engrosamiento parietal asimétrico en el segmento superior del lóbulo inferior derecho (imagen 178), sin cambios. Superficies pleurales y pericardio sin alteraciones. Corazón de tamaño normal. Grandes vasos mediastínicos de trayecto y calibre normales. Ateromatosis aórtica No se observa linfonodos mediastínicos aumentados de tamaño. Linfonodos hiliares derechos de hasta 9 mm, sin cambios. Espondilosis dorsal multisegmentaria, no se observan lesiones de aspecto agresivo. Ascenso de esofago-yeyuno anastomosis hacia el tórax, sin cambios. Se ha retirado reservorio de quimioterapia pectoral izquierdo.

Impresión:
Nódulos pulmonares inespecíficos sin cambios. Resto sin variaciones significativas.